TOMOGRAFÍA COMPUTADA DE TÓRAX

HALLAZGOS:
Árbol traqueo-bronquial principal permeable. Pulmones adecuadamente insuflados, sin imágenes de condensación . Nódulo sólido de 4 mm en el segmento inferior lingular (Imagen 71). Tenues opacidades en vidrio esmerilado subpleurales del segmento apicoposterior izquierdo. Superficies pleurales y pericardio sin alteraciones. Corazón de tamaño normal. Grandes vasos mediastínicos de trayecto y calibre normales. No se observan linfonodos mediastínicos aumentados de tamaño. Esqueleto torácico sin lesiones. Cambios degenerativos de la columna dorsal y acuñamiento anterior del cuerpo vertebral de T7. Adenopatías axilares derechas de hasta 14 mm de diámetro menor.

IMPRESIÓN:
Tenues opacidades en vidrio esmerilado del LSI, inespecíficas. Pequeño nódulo pulmonar sólido lingular de naturaleza indeterminada. Fractura de aspecto anterior del cuerpo vertebral de T7. Adenopatías axilares derechas.